Tomografía computada de tórax
Descripción de hallazgos: Árbol traqueo-bronquial principal permeable. En parénquima pulmonar se identifican múltiples opacidades difusas, en vidrio esmerilado, distribuidas al azar, de predominio periférico y en ápices pulmonares, con escasas imágenes de relleno alveolar que se distribuyen mayormente en el lóbulo inferior izquierdo. Escasas opacidades nodulares basales izquierdas. Leve derrame pleural bilateral, mayor a derecha, asociado a densidades lineales basales posterior izquierdas, de aspecto atelectásico. Corazón de tamaño normal. Percardio sin alteraciones Grandes vasos mediastínicos de trayecto y calibre normales, con placas de ateroma calcificadas en arco aórtica y vasos supra aorticos. Linfonodos mediastínicos aumentados de tamaño. Esqueleto torácico sin lesiones. Colelitiasis como hallazgo incidental.
Impresión: Las opacidades parenquimatosas descritas impresionan de origen inflamatorio - infeccioso. Leve derrame pleural bilateral. Adenopatías mediastínicas. Ateromatosis calcica aórtica y de vasos supra aórticos.